Tomografía computada de tórax

Descripción de hallazgos:
Reservorio quimioterapia en región pectoral derecha, con extremo distal en vena cava superior. Tráquea y bronquios principales permeables, de calibre normal. Persisten nódulos sólidos del lóbulo inferior izquierdo, sin cambios de morfología ni tamaño, en segmento superior (imagen 144) y basal posterior (imagen 197). No se observa nuevas lesiones. Sin condensación, derrame pleural ni neumotórax. Trazas de enfisema. No se observa linfonodos mediastínicos mayores de 10 mm. Grandes vasos mediastínicos de calibre y trayecto normal. Pequeñas placas parietales calcificadas en arco aórtico. Calcificaciones de la válvula mitral y arteria coronaria izquierda. Signos de trombosis venosa crónica yugular interna y braquiocefálica derecha , asociado a estenosis filiforme de la vena cava superior, similar al estudio previo. Corazón de tamaño normal. Nódulo calcificado en tejido paracardíaco izquierdo, sin cambios. Sin derrame pericárdico. Cambios degenerativos de columna vertebral.

Impresión diagnóstica:
Nódulos pulmonares sin cambios. Trombosis venosa crónica de vena yugular y braquiocefálica derechas, estenosis de la vena cava superior. Ateromatosis aórtica y coronaria.